TC de tórax
Hallazgos: Árbol traqueo-bronquial principal permeable. No han aparecido imágenes de condensación ni nódulos sospechosos. Algunas bandas atelectásicas apicales derechas, estables. Superficies pleurales y pericardio sin alteraciones. Corazón de tamaño normal. Grandes vasos mediastínicos de calibre y trayecto conservado. Como variante anatómica se identifica origen de la arteria carótida común izquierda del tronco braquiocefálico. No se identifican linfonodos mediastínicos aumentados de tamaño. Imagen de partes blandas en el mediastino anterior, con tejido adiposo asociado compatible con hiperplasia tímica. Esqueleto torácico sin lesiones óseas traumáticas ni destructivas evidentes. Algunos cambios degenerativos de la columna dorsal. Cambios postquirúrgicos en mama derecha.